TC DE TÓRAX
DESCRIPCIÓN DE HALLAZGOS: Artefacto de movimiento respiratorio, que limita la evaluación. Vía aérea principal permeable. No se observan focos de condensación. Bandas atelectásicas subsegmentarias bibasales y atelectasias en las regiones gravitatorio dependientes de ambos pulmones, discretamente mayor a derecha. Se ha desarrollado mínimo derrame pleural bilateral. El tronco de la arteria pulmonar mide 34 mm de diámetro. El resto de los grandes vasos mediastínicos de trayecto y calibre habitual. Leve ateromatosis calcificada de arco aórtico. Catéter venoso de inserción periférica derecho con extremo distal en vena cava superior. Corazón de tamaño normal, no se observa derrame pericárdico. No se observan linfonodos mayores de 10 mm. No se observa lesiones óseas de aspecto agresivo. Cirrosis hepática, asociado a esplenomegalia, colaterales portosistémicas y ascitis moderada, esta última de mayor cuantía.
IMPRESIÓN: Examen sin evidencia de neumonía. Mínimo derrame pleural bilateral. Atelectasias bilaterales. Dilatación del tronco de la arteria pulmonar. Ascitis moderada, de mayor cuantía. Resto sin cambios.